Tomografía computada de tórax

Hallazgos:
Vía aérea principal permeable. Opacidades pulmonares alargadas periféricas en segmento posterior del lóbulo superior derecho y segmento lateral del lóbulo medio, que se corresponden con zonas de infarto antiguo. Foco de condensación de densidad heterogénea, de base pleural, ubicada en el lóbulo inferior derecho, de menor volumen que en estudio reciente. Leve derrame pleural derecho, con contornos convexos, lo que sugiere algún grado de tabicación. No se observa neumotórax. Grandes vasos mediastínicos de calibre y trayecto conservado, con placas de ateroma parietales aórticas. Corazón algo aumentado de tamaño. Calcificaciones en arterias coronarias. Linfonodos mediastínicos paratraqueales superiores derechos de hasta 12 mm.

Impresión:
Secuelas de infarto antiguo. Foco de condensación del lóbulo inferior derecho que dada sus características impresiona corresponder a un infarto pulmonar reciente. Leve derrame pleural derecho, con algunos signos de tabicación. Ateromatosis aorto-coronaria. Cardiomegalia. Linfonodos mediastínicos derechos levemente aumentados de tamaño.